Tomografía computada de tórax

Hallazgos:
Vía aerea central permeable. No se observan imágenes de condensación en el parénquima pulmonar. El pequeño nódulo apicoposterior del LSI no presenta cambios, mide 3 mm. No se observan nuevos nódulos pulmonares. No se observa derrame pleural ni neumotorax. Grandes vasos mediastínicos de trayecto y calibre normal. Corazón de tamaño normal. No se observa linfonodos mediastínicos aumentados de tamaño.

Impresión:
Pequeño nódulo pulmonar izquierdo sin cambios.